Descripción de hallazgos:
Aorta torácica permeable y de calibre conservado, sin hematoma intramural ni flap de disección. No se observa cambios inflamatorios perivasculares. Troncos supraaórticos, arteria mesentérica superior, tronco celíaco y arterias renales permeables y de calibre normal en el origen. Tronco arterial pulmonar de calibre normal, sin trombos en sus ramas principales. Leve dilatación de la rama izquierda de la arteria pulmonar. No se observa derrame pleural ni pericárdico. No se identifica adenopatías. Corazón de tamaño normal, sin derrame pericárdico. Fino foco de hipodensidad subendocárdica en la pared septal del VI en el tercio medio. Vía aérea principal permeable. Bronquiolectasia quística en el segmento basal lateral del lóbulo inferior derecho. No se observa focos de condensación. Nódulo calcificado en lóbulo superior derecho, benigno. Nódulos pulmonares sólidos en el segmento basal lateral y basal anteromedial del lóbulo inferior izquierdo (3), el mayor de 5 mm. No se observa lesiones óseas destructivas. Múltiples cálculos calcificados en el lumen vesicular. Disminución difusa de densidad hepática, compatible con esteatosis.

Impresión:
Fino foco de hipodensidad subendocárdica ventricular izquierda, que pudiera ser de origen isquémico. Pequeños nódulos pulmonares de naturaleza indeterminada. Colelitiasis.